Tomografía computada de tórax

Descripción de hallazgos:
Traquea y bronquios principales permeables y de calibre normal. No se observan lesiones endobronquiales. Engrosamiento de paredes bronquiales de las regiones centrales que puede estar dado por edema intersticial. Leve aumento de densidad en vidrio esmerilado en el segmento posterior y lateral del lóbulo inferior izquierdo asociado a leve derrame pleural. No se observan masas ni nódulos pulmonares. Dilatación del tronco de la arteria pulmonar la que alcanza un diámetro de 3,3 cm. Marcapaso con electrodos en aurícula, ventrículo y seno coronario. Linfonodos mediastínicos aumentados de tamaño en situación para traqueal, y prevascular, el mayor de ellos de 11 mm. Líquido libre intra abdominal.

Impresión:
Leve aumento de densidad en vidrio esmerilado en el lóbulo inferior izquierdo que puede corresponder a la localización del sangramiento. Leve derrame pleural izquierdo. Cardiomegalia . Signos de congestión e hipertensión pulmonar. Linfonodos mediastínicos aumentados de tamaño que pueden estar también en el contexto de la insuficiencia cardíaca.